Tomografía computada de tórax

Descripción de hallazgos:
Tráquea y bronquios principales permeables. En especial la imagen endobronquial a izquierda ya no es visible, no observando nuevas lesiones endobronquiales. Cambios de resección del LM, sin proliferación en torno al muñón. El LID persiste con atelectasia subtotal, en el espesor de la cual es posible identificar un área tumefacta de 29 mm (imagen 98), más evidente que en estudio previo, lo que podría guardar relación con factores técnicos (estudio no contrastado por previo).Distorsión de los bronquios segmentarios, e imagen lineal densa de sutura. Derrame pleural derecho de leve cuantía. Pequeño nódulo de 5 mm en LSI sin cambios. Parénquima pulmonar presenta moderado enfisema de distribución centroacinar, que no han variado. Aorta, arteria pulmonar de calibre normales, con abundante calcificaciones aórtica y coronaria. Corazón de tamaño normal. En hilio pulmonar izquierdo es visible una adenopatía de 9 mm, lo que no era visible en estudio previo, lo que puede guardar relación con factores puramente técnicos (el estudio previo corresponder a un examen no contrastado). Reservorio de quimioterapia en pared torácica superior derecha, con extremo distal del catéter en vena cava superior.

Impresión diagnóstica:
Control de neoplasia diseminada. La lesión endobronquial del bronquio izquierdo ya no es visible. Atelectasia parcial del LID, en su espesor se reconoce un área tumefacta correspondiente a nódulo, adenopatía en hilio izquierdo de 9 mm, ambas imágenes son más evidentes que en estudio previo, lo que podría guardar relación con factores técnicos (uso de medio de contraste ev.).